TC de tórax

Descripción de hallazgos:
Artefacto de movimiento hacia las bases, lo que limita la interpretación a este nivel. Adecuada opacificación de la arteria pulmonar y sus ramas. No se observan defectos de llene en el árbol arterial pulmonar compatibles con trombos. Tronco de la arteria pulmonar de 31 mm de diámetro, sin cambios. Corazón de tamaño normal con relación VD/VI mayor a 1, asociado a prominencia de arterias bronquiales y atenuación en mosaico, lo que pudiera estar en el contexto de hipertensión pulmonar crónica. Calcificaciones coronarias y valvular aórtica. Aorta de calibre normal. Ateromatosis cálcica parietal marginal. No se observan linfonodos mediastínicos aumentados de tamaño.Linfonodos hiliares bilaterales de hasta 8 mm. Leve derrame pleural bilateral, mayor a derecha. Derrame pericárdico leve, de mayor cuantía que en examen previo. Árbol traqueo-bronquial principal permeable. No se observan focos de condensación. Persisten los tres nódulos de hasta 8 mm en el segmento anterior del lóbulo superior derecho y en el segmento basal lateral del lóbulo inferior izquierdo. No han aparecido nuevos nódulos. Opacidades nodulares subpleurales bilaterales sin cambios. Atelectasias subsegmentarias bibasales. Esqueleto torácico sin lesiones traumáticas ni infiltrativas evidentes. Incidentalmente se observa líquido peritoneal perihepático.

Impresión:
Examen sin evidencias de tromboembolismo pulmonar. Hallazgos sugerentes de hipertensión pulmonar. Nódulos pulmonares bilaterales, sin cambios. Derrame pleural bilateral leve. Leve derrame pericardico. Ateromatosis aorto-coronaria. Ascitis.